INFORME DE TC DE TÓRAX

HALLAZGOS:
Vía aérea principal permeable. Leve enfisema paraseptal. No se observan imágenes de condensación ni nódulos pulmonares mayores de 4 mm. Superficies pleurales y pericardio sin alteraciones. Corazón de tamaño normal. Grandes vasos mediastínicos de trayecto y calibre normales. Múltiples linfonodos mediastínicos, el mayor de ellos subaórtico de 6 mm. Esqueleto torácico sin lesiones traumáticas ni infiltrativas evidentes.

IMPRESIÓN DIAGNÓSTICA:
Examen sin evidencia de diseminación intratorácica de primario conocido.